Tomografía computada de tórax
Descripción de hallazgos: Aorta torácica de calibre normal y permeable. Prótesis de aorta ascendente con válvula aórtica. No se observa imágenes espontáneamente hiperdensas parietales ni flap de disección. No se observa hallazgos sugerentes de leak perivalvular, dehiscencias ni pseudoaneurismas. No hay fugas del medio de contraste en aorta ascendente. No se reconocen vegetaciones en la válvula aórtica. Algunas placas de ateroma parietales. El tronco de la arteria pulmonar mide 33 mm. Cavidades izquierdas levemente aumentadas de tamaño. Electrodos marcapasos ubicados en aurícula derecha, ventrículo derecho y ventrículo izquierdo. No se observa derrame pericárdico. No se identifican linfonodos mediastínicos mayores de 10 mm. Vía aérea principal permeable. Pulmones sin imágenes de condensación. No se observa derrame pleural ni neumotórax. Colelitiasis. Pequeñas calcificaciones en cuerpo y cola del páncreas. Suturas metálicas de esternotomía continuas.
Impresión: Prótesis de aorta ascendente y válvula aórtica sin signos de complicación. Ateromatosis de aorta torácica. Cardiomegalia. Aumento de calibre de la arteria pulmonar. Colelitiasis. Calcificaciones pancreáticas.